Informe de TC de tórax
Hallazgos: Vía aérea principal permeable. Algunas bronquiectasias cilíndricas en el lóbulo medio y lóbulo superior izquierdo, con impactaciones mucosas hacia distal. Atelectasia parcial del lóbulo medio, que no estaba presente en estudio previo y atelectasia del segmento apicoposterior de lóbulo superior izquierdo, esta última sin cambios. No se observa focos de condensación ni nódulos de carácter sospechoso. Grandes vasos mediastínicos permeables y de calibre normal. Corazón de tamaño normal. Calcificaciones en arterias coronarias, no se observa derrame pericárdico. Reservorio subcutáneo pectoral derecho, con extremo de catéter en vena cava superior. Superficie pleural lisa, no se observa derrame. Sin lesiones óseas de carácter destructivo.
Impresión: Sin evidencia de diseminación torácica. Atelectasia crónica del segmento apicoposterior de lóbulo superior izquierdo y atelectasia parcial del lóbulo medio. Bronquiectasias bilaterales.